Tomografía computada de tórax

Hallazgos:
Traqueocele cervical posterior derecho, de 4 mm, sin cambios. Pulmones adecuadamente insuflados. Múltiples quistes pulmonares difusos, bilaterales, de hasta 12 mm de diámetro, sin cambios significativos respecto a estudio previo. Vasos medistínicos de calibre conservado. Escasa ateromatosis aórtica. No se observan linfonodos mediastinicos, hiliares ni parietales aumentados de tamaño. Corazon de tamaño normal. No se observa derrame pleural ni pericárdico. Estructura ósea sin hallazgos relevantes.

Impresión diagnóstica:
Control lingangioleiomiomatosis, sin cambios respecto a estudio previo.